Tomografía computada de tórax

Hallazgos:
Árbol tráqueo-bronquial principal permeable. Atelectasia subsegmentaria lingular izquierda. Grandes vasos mediastínicos de trayecto y calibre normal. Aorta ascendente mide 33 mm, tronco de la pulmonar mide 26 mm y aorta descendente mide 25 mm a nivel de la carina. Pulmones bien insuflados, sin imágenes de condensación ni nódulos. No se observa derrame pleural ni pericárdico. No se observa linfonodos mediastínicos aumentados de tamaño. Corazón de tamaño normal. Ateromatosis cálcica coronaria.

Impresión:
Ateromatosis calcica coronaria.